TC de tórax

Descripción de hallazgos:
Vía aérea principal permeable. Leve engrosamiento parietal bronquial y secreciones en el lumen de la tráquea proximal. No se observa focos de condensación. Enfisema pulmonar centrolobulillar moderado y paraseptal leve. Algunos nódulos calcificados en los lóbulos superiores y segmento superior del lóbulo inferior izquierdo, con retracción del parénquima adyacente, de aspecto secuelar. Nódulo pulmonar sólido redondo de 7 mm en el segmento basal lateral del lóbulo inferior derecho (imagen 169, serie 3). No se identifica derrame pleural. Grandes vasos mediastínicos permeables y de calibre conservado. Placas de ateroma calcificadas y no calcificadas parietales aórticas, varias de superficie ulcerada en arco y aorta descendente. Tiroides aumentada de tamaño, con nódulos bilaterales. No se identifica linfonodos mayores de 10 mm ni lesiones óseas de carácter agresivo.

Impresión:
Nódulo pulmonar del lóbulo inferior derecho, de naturaleza indeterminada. Enfisema pulmonar. Ateromatosis aórtica. Bocio nodular.